TC de tórax

Hallazgos:
Artefacto de movimiento que limita parcialmente el estudio. Vía aérea principal permeable. Engrosamiento difuso de las paredes bronquiales. Engrosamiento septal liso de predominio en lóbulos superiores e inferiores. Atelectasias pasivas parciales de lóbulos inferiores. Moderado derrame pleural bilateral, de mayor cuantía. Corazón aumentado de tamaño a expensas de cavidades izquierdas. Calcificaciones coronarias y del plano valvular aórtico. Stent en territorio coronario izquierdo. Ha aparecido leve derrame pericárdico, de predominio posterior. Tronco de la arteria pulmonar mide 32 mm, sin cambios. Calcificaciones parietales aórticas y de troncos supraaórticos. Adenopatías mediastínicas de hasta 17 mm, sin cambios. Resto del estudio sin cambios significativos que consignar.

Impresión:
Aumento de los signos de edema pulmonar y del derrame pleural bilateral, actualmente moderado. Ha aparecido leve derrame pericárdico. Resto sin cambios significativos que consignar.